TC de tórax

Hallazgos:
La mayoría de los nódulos y opacidades nodulares no presentan cambios. Han aparecido dos imágenes nodulares, de límites parcialmente delimitados, contiguas en el límite entre segmento superior y basal posterior del lóbulo inferior derecho, que mide 13 mm de diámetro. Ha aumentado de tamaño levemente un nódulo de segmento basal posterior derecho que medía 6.7 mm y actualmente mide 7.3 mm. Ha aumentado significativamente una opacidad nodular en el lóbulo inferior izquierdo que medía 4 mm y actualmente mide 10 mm. No se observan focos de condensación ni derrame pleural. Persiste un patrón reticular basal periférico, sin cambios. Corazón y grandes vasos mediastínicos sin variaciones. Ateroesclerosis aórtica y coronaria. Linfonodos hiliares y mediastínicos de tamaño normal. Linfonodos supraclaviculares derechos de hasta 19 mm sin variaciones significativas. No se observan lesiones óseas destructivas. Leve disminución de altura de la plataforma superior del cuerpo vertebral T11.

Impresión diagnóstica:
Aumento de tamaño de dos nódulos pulmonares y aparición de una opacidad nodular en el lóbulo inferior derecho respecto a estudio anterior. Linfonodos supraclaviculares derechos levemente aumentados de tamaño, sin cambios significativos. Ateromatosis aórtica y coronaria.